Tomografía computada de tórax
Hallazgos: Tráquea y bronquios principales permeables. Bronquiectasias cilíndricas en lóbulo medio, sin engrosamiento parietal. Se ha resuelto la mayor parte de las opacidades descritas en estudio previo, persisten pequeños focos de bronquiolitis en ambos lóbulos superiores. Opacidad periférica poligonal de 8 mm en el lóbulo medio (imagen 96), sin cambios, sugerentes de un linfonodo. No hay derrame pleural ni pericárdico. Corazón y vasos del mediastino de calibre y trayecto normal. No hay adenopatías mediastínicas.
Impresión: Resolución de la mayor parte de los focos de aspecto inflamatorio en ambos campos pulmonares. Pequeños focos residuales con aspecto de bronquiolitis en ambos lóbulos superiores. Imagen nodular en lóbulo medio sugerente de un linfonodo intrapulmonar sin cambios.